TC de tórax
Hallazgos: Árbol tráqueo-bronquial principal permeable. Persiste sin cambios la atelectasia del lóbulo superior y segmentos superior y basal anteromedial del lóbulo inferior a izquierda, asociado a extensas bronquiectasias quísticas y calcificaciones pleuropulmonares de aspecto secuelar. Patrón de atenuación en mosaico pulmonar derecho. Derrame pleural bilateral leve, mayor a derecha, con densidad de líquido, sin cambios significativos en su cuantía, asociado a atelectasia parcial pasiva de los segmentos basal posterior y basal lateral del lóbulo inferior a derecha, también sin cambios. Grandes vasos mediastínicos de trayecto normal. Arteria pulmonar dilatada, mide 33 mm. Ateromatosis cálcica aorto-coronaria y de vasos supraaórticos. Corazón aumentado de tamaño a expensas de cavidades derechas, con relación VD/VI mayor a 1. No se observa linfonodos mediastínicos aumentados de tamaño. Esqueleto toráxico sin lesiones traumáticas ni sustitutivas. Leve cantidad de líquido perihepático y periesplénico.
Impresión: Secuelas de TBC pulmonares izquierdas sin cambios significativos con respecto a estudios previos. Derrame pleural bilateral leve, mayor a derecha, asociado a atelectasia parcial basal derecha, sin cambios. Cardiomegalia. Signos de hipertensión pulmonar. Ateromatosis cálcica aorto - coronaria y de troncos supraaórticos. Leve ascitis. /addendum 6-Jan-15 Addendum creado por [NOMBRE] Addendum: Se revisan las imagenes, se observa un drenaje venoso anómalo del lóbulo superior derecho que drena a la vena cava superior.